ANTECEDENTES CLÍNICOS:
Síndrome de ocupación pleural. Dudoso antecedente de tuberculosis pleuropulmonar. Anemia hemolítica en tratamiento.

DESCRIPCIÓN DE HALLAZGOS:
Extensa placa pleural izquierda, en mayor proporción calcificada, con retracción y que determina disminución global de volumen del hemitórax izquierdo. No se observa derrame pleural. Parénquima pulmonar sin focos de condensación. En la región anterior derecha se observan dos opacidades nodulares de contornos parcialmente delimitados, posiblemente de origen inflamatorio. Tenue aumento atenuación en vidrio esmerilado y retículo adyacente a la superficie pleural en hemitórax derecho. Aorta torácica de trayecto y calibre conservado. Placas de ateroma calcificadas en la pared aórtica y arterias coronarias. Aumento calibre y arteria pulmonar, mide 31 mm y corazón de tamaño normal. Estructura ósea sin lesiones destructivas o infiltrativas. Cambios degenerativos glenohumerales, mayor a derecha.

IMPRESIÓN DIAGNÓSTICA:
Compatible con fibrotórax izquierdo. Dos pequeñas opacidades nodulares parcialmente definidas en el hemitórax derecho, posiblemente de origen inflamatorio. Reticulado subpleural derecho inespecífico. Aumento de calibre de la arteria pulmonar Aterosclerosis aórtica y coronaria.